TC de tórax

Hallazgos:
Examen técnicamente adecuado, con buena opacificación de la arteria pulmonar y sus ramas. No se observan defectos de llene endovasculares en el árbol arterial pulmonar compatibles con trombos. Tronco de la arteria pulmonar de 28 mm de diámetro. Relación VD/VI < 1. Ambos valores en rango normal. Aorta ascendente, arco aórtico y aorta descendente permeables, sin evidencias de disección. Troncos arteriales supraaórticos sin alteraciones. Se observan pequeñas placas de ateroma calcificadas en el arco aórtico y en el origen de las ramas de la aorta abdominal. Linfonodos mediastínicos de tamaño normal. Corazón levemente aumentado de tamaño. Cable de marcapasos con su extremo distal en el ápex del ventrículo derecho Pericardio sin alteraciones. Derrame pleural laminar izquierdo. Árbol traqueo-bronquial principal permeable. Pulmones hipoinsuflados. Se observan múltiples áreas de densidad en vidrio esmerilado, bilaterales, algunas confluentes, de distribución mayoritariamente peribronquial, mayores en los lóbulos inferiores, no visualizadas en examen previo. Esqueleto torácico sin lesiones.

Impresión diagnóstica:
Examen sin evidencias de tromboembolismo pulmonar ni disección aórtica. Múltiples imágenes pulmonares de densidad en vidrio esmerilado, bilaterales, no visibles en examen previo, que pueden ser de origen infeccioso o corresponder a focos de hemorragia alveolar. Correlacionar con cuadro clínico. Resto del examen sin cambios significativos respecto a examen previo.